DESCRIPCIÓN DE HALLAZGOS:
Árbol traqueobronquial principal permeable. Pulmones adecuadamente insuflados, sin imágenes de condensación. Nódulo subsólido de 4 mm el segmento basal posterior del LID (imagen 204), nódulos sólidos de 3 mm en el segmento superior de LID (imagen 159) y en segmento apicoposterior del LSI (imagen 77). Nódulos poligonales con aspecto de linfonodo pulmonar, uno apicoposterior izquierdo y otro pericisural derecho (imágenes 87 y 135), benignos. Superficies pleurales sin alteraciones. Corazón de tamaño normal. Pericardio sin alteraciones. Grandes vasos mediastínicos de calibre normal. No se observan linfonodos mediastínicos aumentados de tamaño. Esqueleto torácico sin lesiones de aspecto agresivo. Disminución de la densidad hepática.

IMPRESIÓN:
Sin evidencias de neumonía. Pequeños nódulos pulmonares presuntamente benignos. Dado antecedente de tabaquismo podría ser útil controlar con TC en 12 meses. Esteatosis hepática.